Hallazgos: Examen técnicamente limitado por artefacto de movimiento respiratorio. Se logra buena opacificación de la arteria pulmonar y sus ramas. No se observan defectos de llene en el árbol arterial pulmonar compatibles con trombos. Tronco de la arteria pulmonar de 25 mm de diámetro. Cámaras cardiacas de tamaño conservado, con relación VD/VI < 1. Pericardio sin alteraciones. Clips de revascularización miocárdica. Grandes vasos mediastínicos de calibre y trayecto conservado. La aorta ascendente tiene un diámetro de 36 mm y la aorta descendente 26 mm. Placas de ateroma calcificadas parietales en la aorta. No se observan linfonodos mediastínicos aumentados de tamaño. Árbol traqueo-bronquial principal permeable. Derrame pleural bilateral, de mayor cuantía a izquierda, con componente intracisural y algunas áreas loculadas en el tercio superior del pulmón izquierdo. Algunas densidades centrolobulillares mal definidas en la periferia del lóbulo inferior derecho. Atelectasia parcial en el lóbulo superior izquierdo, que genera tracción del contorno mediastínico. Fenómenos atelectásicos bi basales. Esternotomía con alambres continuos. Gruesos osteofitos marginales en la columna dorsal. Pequeño quiste de 7 mm en el segmento hepático VIII. Se visualizan al menos 6 cálculos densos en el interior de la vesícula biliar.
Impresión diagnóstica: Examen sin evidencias de tromboembolismo pulmonar. Derrame pleural bilateral con signos de leve tabicación a izquierda en la región superior. Densidades centrolobulillares mal definidas en el lóbulo inferior derecho, de naturaleza indeterminada. Ateromatosis aortica. Colelitiasis.